TC de tórax

Hallazgos:
Artefacto por movimiento respiratorio, que disminuye la calidad de imagen. Vía aérea permeable, de calibre normal, discreto engrosamiento de las paredes bronquiales. Impactaciones mucosas de la vía aérea distal del lóbulo superior derecho. Moderado enfisema pulmonar centrolobulillar. No se observa focos de condensación ni nódulos pulmonares de carácter sospechoso. Engrosamientos pleuroparenquimatosos apicales bilaterales, mayor a derecha. No se observa derrame pleural ni signos de enfermedad intersticial. Grandes vasos mediastínicos de calibre normal, calcificaciones parietales aórticas. Corazón de tamaño normal, extensas calcificaciones coronarias, no se observa derrame pericárdico. No se identificaron adenopatías ni lesiones óseas de aspecto agresivo. Pequeña hernia hiatal por deslizamiento. Lesiones focales hepáticas hipodensas a derecha y nódulo exofítico hipodenso renal izquierdo, que pueden corresponder a quistes. Atrofia renal izquierda y focos de adelgazamiento del parénquima renal derecho.

Impresión diagnóstica:
Enfisema pulmonar. Ateromatosis aortocoronaria. Hernia hiatal.